Tomografía computada de tórax
Hallazgos: Disminución de calibre focal de la vena subclavia derecha en relación a la confluencia con la vena yugular interna, con disminución de aproximadamente un 50% de su calibre. No se identifican trombos en su trayecto. Circulación venosa colateral en región pectoral y axilar derechas . Venas subclavia derecha, innominadas, yugulares internas y cava superior sin alteraciones en su calibre. Aorta torácica permeable, de calibre normal, con placas ateromatosas de un mixtas. Troncos vasculares supraaórticos de origen convencional, permeables y de calibre conservado. Tronco de la arteria pulmonar de calibre normal, mide 21 mm de diámetro. No se identifican trombos en sus ramas principales. Corazón de tamaño normal. Pericardio fino y sin derrame. Calcificaciones coronarias. Linfonodos mediastínicos de tamaño normal. Superficies pleurales sin alteraciones. Árbol traqueo-bronquial principal permeable. Parénquima pulmonar sin imágenes de condensación. Atelectasias subsegmentarias bibasales. Alteración difusa de la densidad ósea de la columna vertebral. Disminución de la altura de los cuerpos vertebrales de D5 a D9, asociado a acuñamiento anterior de D5 a D7 y hundimiento de algunas plataformas articulares superiores e inferiores. Como variante anatómica se observa origen independiente de la arteria hepática. Riñones de aspecto atrófico. Signos de oclusión de arteria renal derecha y arteria renal izquierda filiforme.
Impresión: Disminución focal del calibre de la vena subclavia derecha a nivel de la confluencia con la vena yugular. Ateromatosis aorto-coronaria.